Informe de TC de tórax

Hallazgos:
Adecuado contraste de la arteria pulmonar y sus ramas, no se identifica defectos de llene sugerentes de trombos en sus ramas principales. Tronco arterial pulmonar de calibre normal, mide 23 mm. Corazón de tamaño normal. No se observa derrame pericárdico. Calcificaciones en el anillo mitral. Árbol traqueo-bronquial principal permeable. No se identifica imágenes de condensación ni nódulos. Atelectasia parcial de los lóbulos inferiores, asociado a leve derrame pleural bilateral. Ateromatosis parcialmente calcificada aórtica, con placas de superficie irregular hipodensas en la aorta descendente.. No se observan linfonodos mediastínicos aumentados de tamaño. Esqueleto torácico sin lesiones infiltrativas. Acentuados cambios degenerativos glenohumerales. Placas y tornillos de artrodesis en columna dorsolumbar. Catéter central yugular izquierdo con extremo distal insinuado en vena cava superior.

Impresión:
Sin evidencias de tromboembolismo pulmonar. Atelectasia parcial de los lóbulos inferiores. Leve derrame pleural bilateral.